TC de tórax
Antecedentes clínicos: Cáncer de mama, seguimiento, síndrome de dolor lumbar. Se cuenta con examen de mayo de 2017.
Descripción de hallazgos: Vía aérea principal permeable. No se observa focos de condensación ni nódulos pulmonares. Cambios de aspecto actínico en la periferia del lóbulo superior izquierdo. No se observa derrame pleural. Superficie pleural sin alteraciones. Grandes vasos mediastínicos permeables y de calibre conservado. Corazón de tamaño normal, no se observa derrame pericárdico. No se observa adenopatías. Esqueleto torácico sin lesiones infiltrativas.
Impresión: Sin evidencias de diseminación secundaria.